TC de tórax
Descripción de hallazgos: Válvula aórtica tricúspide, de velos finos no calcificados con movilidad normal. Ateromatosis cálcica leve, no complicada del cayado aórtico y aorta descendente. Aorta torácica de calibre y trayecto conservados en todos sus segmentos. No se observa rasgos de disección, hematoma o úlceras penetrantes. Medidas de la aorta: Segmento Medida (mm) Anillo valvular aórtico 24 x 14 Porción sinusal 34 Unión sino-tubular 27 x 27 Aorta ascendente proximal 33 x 33 Aorta ascendente distal 35 x 37 Arco aórtico transverso 35 X 32 Arco aórtico distal 25 X 25 Istmo 23 X 21 Aorta descendente 25 X 26 Aorta infradiafragmática 22 X 23 Aorta a la altura del tronco celíaco 21 X 23 Aorta a la altura de la arteria mesentérica superior 21 X 18 Aorta a la altura de las arterias renales 19 X 18 Aorta infrarrenal 19 X 18 Tronco de la arteria pulmonar de 27 mm de diámetro. Corazón de tamaño normal. Arterias coronarias de origen convencional, con dominancia derecha, sin lesiones obstructivas. Linfonodos mediastínicos de tamaño normal. Superficies pleurales y pericardio sin alteraciones. Árbol traqueo-bronquial principal permeable. Pulmones adecuadamente insuflados, sin imágenes de condensación. Nódulos sólidos de hasta 3 mm en segmento basal posterior de LID, con características de linfonodo, y (imagen 224) y segmento lateral de LM (imagen 146 y 149), con aspecto impactación mucosa bronquiolar. Esqueleto torácico sin lesiones traumáticas ni destructivas, fenómenos degenerativos disco vertebrales dorsales. Hígado de forma y tamaño conservado, con varias imágenes quísticas de hasta 7,5 cm.
Impresión: Examen negativo para síndrome aórtico agudo. Leve ateromatosis de la aorta torácica. Quistes hepáticos.